TC de tórax

Hallazgos:
Tubo orotraqueal ubicado a 4.8 cm. de la carina. Ocupación de los bronquios del lóbulo inferior derecho. No se observa una evidente lesión endobronquial. Corazón de tamaño límite. No se identifica derrame pericárdico. Aorta y ramas supraaórticas principales de calibre normal y permeables. Aterosclerosis aórtica y coronaria. No observo adenopatías mediastínicas. Condensación en segmentos basal posterior y lateral de ambos lóbulos inferiores con disminución de volumen pulmonar. A derecha compromete también el segmento superior y se asocia a opacidades en vidrio esmerilado adyacentes. Derrame pleural laminar bibasal. No se identifica neumotórax. Presencia de sonda enteral con extremo distal en estómago. Vía venosa con un loop en la vena cava. Tiroides heterogénea con pequeños nódulos en su espesor.

Impresión:
Leve condensación de aspecto atelectásico basal bilateral mayor a derecha. Ocupación bronquial en el lóbulo inferior derecho sin evidente lesión endobronquial. Leve derrame pleural. Se sugiere controlar.